TC de tórax
Hallazgos: Enfisema pulmonar centro lobulillar de leve a moderada cuantía. Bronquiectasias cilíndricas y varicosas en todos los lóbulos, con impactación mucosa de algunas de ellas. No se observa focos de condensación. Imágenes lineales de aspecto residual en ambos lóbulos inferiores, língula y lóbulo medio. No se observa derrame pleural. Cámaras cardiacas de tamaño normal. Gruesas calcificaciones en el plano de la válvula aórtica. Aorta ascendente de calibre dentro de rangos normales. Discreta dilatación de la aorta descendente (3,3 cm). Abundantes placas calcificadas en las paredes del arco aórtico.
Impresión diagnóstica: Enfisema pulmonar. Bronquiectasias. Calcificaciones en el plano de la válvula aórtica. Ateromatosis cálcica aórtica.